TOMOGRAFÍA COMPUTADA DE TÓRAX

HALLAZGOS:
Examen técnicamente adecuado, con buena opacificación de la arteria pulmonar y sus ramas. No se observan defectos de llene en el árbol arterial pulmonar compatibles con trombos. Tronco de la arteria pulmonar de 19 mm de diámetro. Cámaras cardiacas izquierdas aumentadas de tamaño, con relación VD/VI < 1. Dilatación de la raíz aórtica. Placas de ateroma parcialmente calcificadas aórticas y coronarias. El resto de los grandes vasos mediastínicos sin alteraciones. No se observan linfonodos mediastínicos aumentados de tamaño. Superficies pleurales y pericardio sin alteraciones. Árbol traqueo-bronquial principal permeable. Bronquiectasia cilíndrica en segmento basal posterior del lóbulo inferior derecho. Pulmones adecuadamente insuflados, sin imágenes de condensación ni nódulos. Enfisema pulmonar paraseptal leve en ambos lóbulos superiores. Engrosamiento septal liso bilateral que de predominio en los lóbulos inferiores, asociado a opacidades en vidrio esmerilado, hallazgos sugerentes de edema pulmonar. Esqueleto torácico sin lesiones traumáticas ni destructivas. cambios degenerativos multisegmentarios de la columna dorsal.

IMPRESIÓN:
Examen sin evidencias de tromboembolismo pulmonar. Signos de leve edema pulmonar. Valorar en contexto clínico. Enfisema pulmonar leve. Cardiomegalia. Dilatación de la raíz aórtica. Ateromatosis aórtica y coronaria.